Hallazgos:
Árbol tráqueo bronquial principal permeable. Grandes vasos mediastínicos de calibre conservado, permeables. Pulmones bien insuflados. Nódulos pulmonares calcificados, sin cambios. En periferia de ambos lóbulos inferiores se observan opacidades focales en vidrio esmerilado No se observa derrame pleural ni neumotórax. No se observa linfonodos mediastínicos aumentados de tamaño. Corazón de tamaño normal. No se observa derrame pericárdico.